Informe de TC de tórax
Hallazgos: Árbol tráqueo-bronquial principal permeable. Grandes vasos mediastínicos de trayecto y calibre normal. Pulmones bien insuflados, sin imágenes de condensación. Nódulos paracisural y de segmento apical de LSD sin cambios. No se observa derrame pleural. No se observa linfonodos mediastínicos aumentados de tamaño. Corazón de tamaño normal. Calcificaciones parietales del arco aórtico.
Impresión: Control coriocarcinoma, nódulo paracisural derecho y del segmento apical del LSD sin cambios respecto a examen previo. Ateromatosis aórtica.